Tomografía computada de tórax
Hallazgos: Árbol tráqueo-bronquial principal permeable. Grandes vasos mediastínicos de trayecto y calibre normal. Pulmones bien insuflados, sin imágenes de condensación. Se observan cuatro nódulos pulmonares derechos menores de 4 mm, sin cambios respecto al examen anterior. No han aparecido otros nódulos. No se observa derrame pleural. No se observa linfonodos mediastínicos aumentados de tamaño. Corazón de tamaño normal. Esqueleto óseo sin lesiones de aspecto agresivo.
Impresión: Nódulos pulmonares derechos sin cambios respecto al examen previo.